TC de tórax
Descripción de hallazgos: Grandes vasos mediastínicos de calibre y trayecto normal. Árbol traqueo-bronquial principal permeable. Engrosamiento bronquial bilateral segmentario, en ambos lóbulos inferiores. Opacidades mal definidas en vidrio esmerilado en ambos pulmones, de predominio en el lobulo inferior derecho. No se identifican nódulos de aspecto sospechoso. Enfisema centrolobulillar y paraseptal bilateral de predominio lóbulos superiores y segmentos posteriores de ambos lóbulos inferiores. Bandas atelectásicas subsegmentarias bibasales. Leve derrame pleural bilateral mayor a derecha. No se observa derrame pericárdico Adenopatías mediastínicas sub aórticas y paratraqueales inferiores derechas, de hasta 10 mm Corazón de tamaño aumentado a expensas del ventrículo izquierdo. No se observan lesiones óseas destructivas
Impresión: Opacidades mal definidas en vidrio esmerilado en ambos pulmones, de predominio en el lobulo inferior derecho. Considerar proceso inflamatorio infeccioso en evolucion. Signos de enfisema pulmonar bilateral. Adenopatías mediastínicas son aórticas y paratraqueales Leve derrame bilateral mayor a derecha. Cardiomegalia con aumento de tamaño del ventrículo izquierdo.